DESCRIPCIÓN DE HALLAZGOS: Árbol traqueo-bronquial principal permeable. No se observa focos de condensación. Nódulo paracisural derecho de 6 mm, sin cambios. No se observa nódulos sospechosos. Superficies pleurales y pericardio sin alteraciones. Corazón de tamaño normal. Ateromatosis calcificada de arterias coronarias. Grandes vasos mediastínicos de trayecto y calibre normales. Ateromatosis cálcica de la aorta. No se observa linfonodos mediastínicos aumentados de tamaño. Esqueleto torácico sin lesiones traumáticas ni destructivas. Reservorio de quimioterapia en la región pectoral derecha con extremo distal insinuado en aurícula derecha.
IMPRESIÓN DIAGNÓSTICA: Examen sin evidencia de diseminación intratorácica. Ateromatosis cálcica aortocoronaria.